DESCRIPCIÓN DE HALLAZGOS: Árbol tráqueo-bronquial principal permeable. Pulmones sin imágenes de condensación ni nódulos sospechosos. Escasos pequeños nódulos pulmonares izquierdos calcificados, benignos. Opacidades reticulares periféricas en los segmentos anteriores de los lóbulos superiores, y en mayor medida hacia los segmentos posteriores de los lóbulos inferiores, de predominio a derecha, asociadas a tenue patrón en mosaico bilateral y a escasas bronquiectasias cilíndricas y bronquiolectasias por tracción. No se observaba panal. Leve enfisema pulmonar paraseptal. Superficies pleurales y pericárdica sin alteraciones. Leve cantidad de líquido en el saco pericárdico. Corazón aumentado de tamaño principalmente a expensas de las aurículas y ventrículo izquierdo. Grandes vasos mediastínicos de calibre y trayecto normales. Ateromatosis parcialmente calcificada en el arco aórtico y aorta descendente, arterias coronarias y, en menor medida, de troncos supraaórticos. No se observa dilataciones aneurismáticas ni flap de disección. Leve dilatación de arterias bronquiales hasta 2 mm, desde el arco aórtico y aorta descendente proximal. No se observa linfonodos mediastínicos aumentado de tamaño. Esqueleto torácico sin lesiones destructivas ni infiltrativas evidentes. Dispositivo marcapasos pectoral izquierdo, con electrodos ubicados en aurícula y ventrículo derechos. Aumento difuso de tamaño de la glándula tiroides.
IMPRESIÓN: Enfermedad pulmonar intersticial leve, con algunos elementos de fibrosis y leve enfisema pulmonar. Cardiomegalia. Ateromatosis aortocoronaria y de troncos supraaórticos. Bocio difuso. Leve dilatación de arterias bronquiales.